INFORME DE TC DE TÓRAX
HALLAZGOS: Drenaje pleural izquierdo con su extremo distal en el tercio superior. Pequeño neumotórax anterior e inferior izquierdo. Derrame pleural bilateral. Imágenes de trombo en ramas inter lobares y en ramas segmentarias de los lóbulos superior, el lóbulo medio y ambos lóbulos inferiores. Opacidades parenquimatosas pulmonares en ambas bases, con áreas menos perfundidas. El tronco de la arteria pulmonar se observa de calibre en el limite normal superior. Relación ventrículo derecho - ventrículo izquierdo mayor a 1. Enfisema subcutaneo en la pared torácica izquierda.
IMPRESIÓN DIAGNÓSTICA: Tromboembolia pulmonar en arterias centrales y segmentarias Signos sugerentes de sobre carga del ventrículo derecho.